Informe de TC de tórax

Hallazgos:
Árbol tráqueo-bronquial principal permeable. Impactación mucosa en la vía aérea distal de los lóbulos inferiores. No observo imágenes de condensación. Persisten nódulos calcificados, previamente descritos (imagen 66 e imagen 126). No han aparecido otros nódulos. Engrosamientos pleurales bilaterales, secundario a pleurodesis, sin cambios respecto a estudio previo. Corazón de tamaño normal. Pericardio sin alteraciones. Ateromatosis de vasos supraaórticos, aórtica y coronaria. Destaca placa ateromatosa parcialmente calcificada en el origen de la arteria subclavia derecha que determina disminución del calibre el lumen mayor del 80%. Reservorio de quimioterapia sobreproyectado a la región pectoral izquierda cuyo extremo distal se ubica en el tronco venoso braquiocefálico ipsilateral. El linfonodo retrotraqueal derecho ha aumentado de tamaño, actualmente mide 10 mm versus 7 mm en el estudio previo. Similar comportamiento exhiben las adenopatías axilares izquierdas, las cuales actualmente miden 20 y 12 mm versus 17 y 10 mm. La adenopatía retrocrural derecha sin cambios, mide 7 mm. Esqueleto óseo torácico sin evidencias de lesiones óseas traumáticas ni destructivas. Espondilosis dorsal multisegmentaria. Elementos de osteosíntesis de la cabeza humeral derecha.

Impresión diagnóstica:
Control de Ca ovárico, con leve aumento en el tamaño de las adenopatías retrotraqueal derecha y axilares izquierdas. Ateromatosis aórtica y coronaria, con estenosis crítica en relación al nacimiento de la arteria subclavia derecha. Resto del estudio sin cambios significativos.